TC de tórax
Hallazgos: Se obtuvo representación óptima del territorio arterial pulmonar, con inyección de contraste endovenoso, demostrando tronco de la arteria pulmonar de 31 mm de diámetro, defectos netos bilaterales, que a derecha ocupan parcialmente la rama para el lóbulo superior derecho, completamente la rama del lóbulo medio y parcialmente la rama del lóbulo inferior derecho, con respecto a estudio previo dichos defectos no presentan cambios significativos, a izquierda, hay una imagen que ocupa gran parte del lumen de la rama principal, adosado en su pared posterior, y que se extiende, ocupando completamente el lumen de la rama para el lóbulo inferior, y el origen de la rama posterior del lóbulo superior, este defecto permanece prácticamente sin cambios, si bien se han repermeabilizado las ramas segmentarias anterior del lóbulo superior y de la língula. Nótese marcada estenosis de todas las ramas segmentarias basales del lóbulo inferior izquierdo, con calibre normal del resto de las ramas segmentarias a ambos lados. Corazón de tamaño normal, con leve dilatación e hipertrofia del ventrículo derecho y rectificación del septo interventricular, aunque la dilatación del ventrículo derecho es menor que en el examen previo. El septo interauricular se observa plano, nótese que era convexo hacia la izquierda en el estudio precedente. Aorta torácica de calibre normal, no observo dilatación de las ramas bronquiales. Mínimo derrame pericárdico. Traquea y bronquios principales permeables. Alteración pulmonar difusa, con patrón de atenuación en “mosaico”, el cual no ha variado en forma significativa al comparar con estudio previo. No se observan focos de consolidación ni derrame pleural. Las imágenes del abdomen superior muestran un pequeño cálculo en la vesícula. Se realizó adquisición en espiración, que no demostró atrapamiento aéreo significativo.
Impresión: Control de tromboembolismo pulmonar crónico, que respecto al control precedente muestra resolución de algunos trombos segmentarios en la língula y lóbulo superior izquierdo, con persistencia del resto de los defectos, destacando un gran defecto central en la rama pulmonar izquierdo, y un defecto en al bifurcación de la arteria interlobar derecha. Signos de hipertensión pulmonar y sobrecarga del ventrículo derecho, aunque de menor cuantía que en el estudio precedente. Alteración de la atenuación pulmonar en “mosaico” que impresiona como atribuible a la alteración vascular pulmonar descrita.